Tomografía computada de tórax
Hallazgos: Árbol traqueobronquial principal permeable. Nódulos pulmonares bilaterales, el mayor de 7 mm en el segmento basal anteromedial del lóbulo inferior izquierdo (imagen 121), que no han variado significativamente de tamaño respecto de examen previo. No se aprecian imágenes de condensación. Bandas atelectásicas bibasales. Superficies pleural y pericárdica sin alteraciones. Corazón de tamaño normal. Calcificación del anillo aórtico y mitral. Grandes vasos mediastínicos sin alteraciones evidentes. Ateromatosis aórtica y vasos supraaórticos y arterias coronarias. Reservorio de quimioterapia sobre el pectoral en el mayor izquierdo y con catéter venoso tamaño que presenta extremo distal en la vena cava superior. No se observan linfonodos mayores de 10 mm en el mediastino. Hernia hiatal con ascenso del fondo gástrico. Cambios degenerativos de columna dorsal. No se observan lesiones destructivas ni traumáticas. Pequeño foco de enostosis de aspecto lateral de la segunda costilla izquierda.
Impresión diagnóstica: Nódulos pulmonares sin cambios significativos respecto a estudio previo. Ateromatosis aortocoronaria y de vasos supraaórticos. Hernia hiatal.